HALLAZGOS: Árbol traqueobronquial principal permeable. Leve dilatación bronquial cilíndrica bibasal sin cambios inflamatorios asociados. No se observan imágenes de condensación ni nódulos. Superficies pleurales y pericardio sin alteraciones. Corazón de tamaño normal. Grandes vasos mediastínicos permeables. Placas de ateroma calcificadas y no calcificadas aorta y territorio de arteria coronaria izquierda. No se observan linfonodos mediastínicos aumentados de tamaño. Esqueleto torácico sin lesiones de aspecto infiltrativo.
IMPRESIÓN: Leve dilatación bronquial cilíndrica basal bilateral Ateromatosis aortocoronaria.